Informe de TC de tórax
Hallazgos: Se compara con tomografía previa del 04/08/2014. Se aprecia remisión importante del compromiso pulmonar difuso con atenuación en vidrio esmerilado. En ambos pulmones persiste sin embargo algunas densidades irregulares reticulares y en vidrio esmerilado en la cortical, muchas de ellas con bronquiolectasias por tracción como signo de fibrosis. No se observa derrame pleural. No se observa neumatocele. Algunas imágenes aisladas de enfisema paraseptal. Tráquea y bronquios principales permeables. Estructuras vasculares mediastínicas de trayecto y calibre normales. No se observa linfonodos mediastínicos aumentados de tamaño. Corazón de tamaño normal. Pericardio fino.
Impresión: Remisión significativa de las opacidades pulmonares difusas por neumonía con pneumocystis Jirovesi.